TC de tórax
Descripción de hallazgos: Árbol traqueo-bronquial principal permeable. Leve engrosamiento bronquial difuso. Bronquiolectasias cilíndricas en língula y lóbulo medio, con algunas impactaciones mucosas. Atelectasia cicatricial en banda en el segmento superior del lóbulo inferior izquierdo. Nódulo en vidrio esmerilado en el segmento apical del lóbulo superior derecho (imagen 54), de 7 mm . Tenues densidades centrolobulillares en vidrio esmerilado periféricas en el pulmón derecho, posiblemente inflamatorias de la vía aérea pequeña. Algunas aéreas de enfisema centrolobulillar en el lóbulo inferior derecho. Pulmones hiperinsuflados, sin imágenes de condensación ni nódulos de aspecto sospechoso. Superficies pleurales y pericardio sin alteraciones. Corazón de tamaño normal. Calcificaciones en arterias coronarias. Grandes vasos mediastínicos de trayecto y calibre normales. Arteria pulmonar con un diámetro de 25 mm. Ateromatosis cálcica extensa de aorta y grandes vasos. No se observa adenopatías. Espondilosis dorsal, resto del esqueleto torácico sin lesiones. Reservorio quimioterapia pectoral derecho, con extremo de catéter en vena cava superior. Algunos nódulos calcificados mamarios bilaterales.
Impresión diagnóstica: Nódulo en vidrio esmerilado apical derecho, de naturaleza indeterminada. Se sugiere controlar en 6-12 meses. Enfisema pulmonar leve y algunos signos inflamatorios de la vía aérea pequeña. Bronquiolectasias bilaterales. Ateromatosis aortocoronaria.